Informe de TC de tórax
Hallazgos: Con respecto a estudio previo se observa tubo traqueal bien posicionado, ya no es visible el enfisema de partes blandas ni tampoco el neumomediastino. Escasa cantidad de secreciones adosadas a la pared izquierda de la tráquea y bronquio izquierdo. Compromiso pulmonar difuso persiste, pero con menor componente de vidrio esmerilado, y mayor cantidad de opacidades lineales septales, con compromiso difuso bilateral. Derrame pleural bilateral de leve cuantía. Calcificaciones aórticas y coronarias, cardiomegalia global. Sonda enteral con esófago torácico con extremo distal dirigido al abdomen. Las imágenes de abdomen superior muestran ascitis moderada y colelitiasis. Vía venosa bilateral, con extremo distal en vena cava superior y marcapaso con punta de los electrodos en la región apical del ventrículo derecho.
Impresión: Resolución del neumomediastino y enfisema subcutáneo. Persistencia del compromiso pulmonar difuso, con mayor componente reticular y de engrosamiento septal. Leve aumento del derrame pleural bilateral. Ascitis, colelitiasis.